Antecedentes clínicos:
Obs enfermedad pulmonar difusa.

Descripción de hallazgos:
Vía aérea permeable. Dilatación bronquial cilíndrica basal bilateral. Aumento atenuación en vidrio esmerilado y retículo bilateral, algo más destacado en el lóbulo medio y la língula. No se observa panalización. No se observan focos de condensación o nódulos mayores de 5 mm. Pleura normal. Aorta de trayecto y calibre conservado con placas de calcio. Algunas calcificaciones coronarias. Arteria pulmonar de calibre normal. Corazón normal. Linfonodos mediastínicos e hiliares de tamaño normal. Esófago de grosor conservado. Hernia hiatal por deslizamiento. Estructura ósea sin lesiones destructivas o infiltrativas.

Impresión:
Bronquiectasias cilíndricas basales. Enfermedad pulmonar intersticial con patrón indeterminado. Hernia hiatal por deslizamiento. Aterosclerosis aórtica y coronaria.